Tomografía computada de tórax

Hallazgos:
Árbol traqueo-bronquial principal permeable. Engrosamiento difuso de las paredes bronquiales. Pulmones sin imágenes de condensación ni nódulos sospechosos. Superficies pleurales y pericardio sin alteraciones. Corazón de tamaño normal. Grandes vasos mediastínicos de trayecto y calibre conservados. Aorta y arterias coronarias con calcificaciones en sus paredes. No se observa linfonodos mediastínicos mayores de 10mm. Espondilosis dorsal. No se observan lesiones óseas destructivas. Nódulo hipodenso tiroideo izquierdo de 25 mm.

Impresión:
Nódulo tiroideo izquierdo. Ateromatosis aortocoronaria.